TC DE TÓRAX
HALLAZGOS: Árbol traqueo-bronquial principal permeable. Opacidad mal definida en vidrio esmerilado en el segmento lateral basal del lóbulo inferior derecho de aproximadamente 32 mm. No se observa focos de condensación. No se observa nódulos mayores a 4 mm. No se observa engrosamiento ni derrame pleural. No se observa engrosamiento ni derrame pericárdico. Corazón de tamaño normal. Grandes vasos mediastínicos de trayecto y calibre normales. No se observan linfonodos mediastínicos aumentados de tamaño. Esqueleto torácico sin lesiones traumáticas ni infiltrativas evidentes. Dos cálculos caliciarios en cada riñón, no obstructivos.
IMPRESIÓN: Opacidad en vidrio esmerilado del lóbulo inferior derecho que puede corresponder a un área de contusión pulmonar. Examen sin evidencia de lesión ósea traumática. Nefrolitiasis bilateral.